Informe de TC de tórax

Hallazgos:
Adecuado contraste de la arteria pulmonar. El diámetro de la arteria pulmonar es normal, mide 26 mm. No se observa defectos de llene sugerentes de trombos en sus ramas principales ni segmentarias. Corazón de tamaño levemente aumentado. La relación VD/VI es mayor a 1. Aorta de trayecto y calibre normales, con placas de ateroma calcificadas aisladas. Como variante anatómica, ambas arterias carótidas comunes se originan de un tronco común en el arco aórtico. Tráquea y bronquios principales permeables. Ocupación por material hipodenso de bronquios basales y consolidación bilateral en los segmentos correspondientes de los lóbulos inferiores. Atelectasias lineales de aspecto residual en los lóbulos superiores. No se observa derrame pleural. No se observa linfonodos mediastínicos aumentados de tamaño. Sonda enteral con extremo distal en estómago.

Impresión:
Examen negativo para tromboembolismo pulmonar. Focos de consolidación asociado a impactación mucosa en lóbulos inferiores. Ateromatosis cálcica aórtica. Dilatacion de cavidades derechas.